TOMOGRAFÍA COMPUTADA DE TÓRAX
HALLAZGOS: Árbol traqueo-bronquial principal permeable. Múltiples focos de condensación bilaterales de distribución periférica, con compromiso de todos los lóbulos, especialmente hacia regiones posteriores. Superficies pleurales y pericardio sin alteraciones. Corazón de tamaño normal. Grandes vasos mediastínicos de trayecto y calibre normales. Ateromatosis de vasos coronarios y stent en tronco coronario izquierdo. No se observan linfonodos mediastínicos mayores de 10 mm. Esqueleto torácico sin lesiones de aspecto agresivo
IMPRESIÓN DIAGNÓSTICA: Hallazgos altamente sospechosos de neumonía COVID 19. Ateromatosis coronaria.